Descripción de hallazgos:
Vía aérea principal permeable. No se identifican imágenes de condensación. En el presente estudio han aparecido múltiples nódulos pulmonares, bilaterales, con distribución al azar y predominio basal, los que miden desde 4 mm hasta 14 mm. no eran evidentes en estudio previo. Trazas de enfisema centrolobulillar y leve enfisema paraseptal, estables. Superficies pleurales y pericardio sin alteraciones. Corazón de tamaño normal. Grandes vasos mediastínicos de calibre y trayecto normales. No se identifican linfonodos mediastínicos aumentados de tamaño. Esqueleto torácico sin lesiones óseas ni destructivas evidentes. Espondilosis dorsal baja.

Impresión:
Múltiples implantes pulmonares bilaterales, no evidentes en estudio previo. Enfisema pulmonar.